DESCRIPCIÓN DE HALLAZGOS:
Examen con adecuada opacificación de la arteria pulmonar y sus ramas. Defecto de llenado central en las ramas segmentarias para los segmentos basales posterior y lateral del lóbulo inferior derecho. No se observan otros defectos de lleno en el árbol vascular arterial pulmonar. El tronco de la arteria pulmonar mide 29 mm. La relación de tamaño entre VD/VI es menor a 1. Grandes vasos mediastínicos de trayecto y calibre normales. Tenue ateromatosis calcificada aórtica. Corazón de tamaño normal. No se observa adenopatías hiliares ni mediastínicas. Árbol traqueo-bronquial principal permeable. No se observan focos de condensación. No se observa nódulos parenquimatosos de aspecto sospechoso. Engrosamiento nodular pleural de 8 mm cercano al ápex derecho en la superficie posterior. No se observa derrame pleural ni neumotórax. No se observa engrosamiento ni derrame pericárdico. Esqueleto torácico sin evidencia lesión ósea traumática ni destructiva

IMPRESIÓN:
Tromboembolismo pulmonar agudo segmentario basal posterior y lateral del lóbulo inferior derecho, sin signos de sobrecarga. Engrosamiento nodular pleural apical posterior derecho, inespecífico. Ateromatosis calcificada aórtica.